Hallazgos: Pulmones hipo insuflados, con artefactos de movimiento que limita técnicamente el estudio. En estas condiciones: Examen técnicamente aceptable, con buena opacificación de la arteria pulmonar y sus ramas segmentarias, donde no se observan defectos de lleno. Dudoso defecto de llene en rama subsegmentaria en la arteria para el segmento basal lateral derecho. Tronco de la arteria pulmonar de 23 mm de diámetro. Cámaras cardiacas de tamaño conservado, con relación VD/VI < 1. Grandes vasos mediastínicos sin alteraciones. No se observan linfonodos mediastínicos aumentados de tamaño. No se observa derrame pericárdico. Derrame pleural bilateral, moderado a izquierda y leve a derecha, asociado a atelectasias que comprometen ambos lóbulos inferiores. No se observan imágenes de condensación. Cambios degenerativos en columna dorsal. Se observan fracturas por aplastamiento de los cuerpos vertebrales de T7, T8 y T12. Fracturas de la segunda hasta la tercera costilla izquierda, dudosa fractura de la quinta costilla izquierda, y en la 7ª y 9ª costillas izquierdas, éstas últimas con signos de consolidación. Fractura de la quinta costilla derecha. Se observan imágenes escleróticas en los arcos costales de ambos lados e imágenes sugerentes de defectos corticales parcialmente en estas evaluables en este estudio con artefactos de movimiento.
Impresión: Examen técnicamente limitado. Dudosos signos de tromboembolismo en rama subsegmentaria del lóbulo inferior derecho. Derrame pleural bilateral. Fracturas costales bilaterales.